Informe de TC de tórax

Descripción de hallazgos:
Árbol traqueo-bronquial principal permeable. Tubo endotraqueal con extremo distal a 4 cm de la carina. Cambios post quírurgico en el mediastino, destacando una colección hemática de 2 cm de espesor y 10cm de longitud que se extiende desde el ápex hasta el borde libre de la pared lateral del ventrículo derecho asociado a moderado neumomediastino.y leve derrame pericárdico, con componente denso. Ha aparecido derrame pleural bilateral mayor a izquierda, denso, con signos de loculación ipsilateral. y atelectasias bibasales. Tronco de la arteria pulmonar de 35 mm de diámetro. Corazón aumentado de tamaño, principalmente a expensas de las aurículas. Signos de reemplazo valvular aórtico y mitral. Ateromatosis cálcica de vasos supraorticos, aorta y coronarias. Suturas metálicas de esternorrafia, continuas.. Se identifican dos tubos de drenaje ingresando bajo el xifoides, con extremo distal en el mediastino anteosuperior y espacio pleural derecho. Cateter de Swan Ganz con extremo distal en arteria pulmonar derecha. Sonda enteral con extremo distal en estómago. Resto del estudio sin cambios significativos.

Impresión diagnóstica:
Hallazgo compatible con un hematoma mediastínico paracardiaco. Moderado neumomediastino y derrame pericárdico, probablemente en contexto de cambios post quirúrgicos.Derrame pleural bilateral con signos de loculación a izquierda. Posible componente hemático en los derrames pleural y pericárdico. Atelectasias bibasales. Signos de hipertensión pulmonar. Resto del estudio sin cambios significativos.